Hallazgos: Examen técnicamente adecuado, con buena opacificación de la arteria pulmonar y sus ramas. No se observa defectos de llene en el árbol arterial pulmonar compatibles con trombos. Tronco de la arteria pulmonar de 29 mm de diámetro. Cámaras cardiacas de tamaño conservado, con relación VD/VI < 1. Leve cantidad de líquido pericárdico. Aorta ascendente, arco aórtico y aorta descendente con algunas calcificaciones parietales que no determinan estenosis significativa. No se observa linfonodos mediastínicos aumentados de tamaño. Moderado derrame pleural bilateral, no presente en examen previo. Placas pleurales calcificadas bilaterales, con compromiso de la pleura mediastínica. Árbol traqueo-bronquial principal permeable. Tubo traqueal con extremo distal a 24 mm de la carina. Pulmones sin imágenes de condensación ni nódulos sospechosos. Atelectasia lobar inferior izquierda. Atelectasias parcial del LID. Fracturas costales antiguas del 8vo y 9no arcos costales izquierdos. Sonda enteral con extremo distal en estómago. Catéter venoso yugular derecho con extremo distal en vena cava superior. Extremo de catéter caliciliar renal izquierda.
Impresión: Examen sin evidencias de tromboembolismo pulmonar. Atelectasia lobar inferior izquierda y parcial del LID. Moderado derrame pleural bilateral. Hallazgos compatibles con enfermedad pleural relacionada a asbesto. Ateromatosis cálcica aortica.